Informe de TC de tórax
Descripción de hallazgos: Examen técnicamente adecuado, con opacificación apropiada de la arteria pulmonar y sus ramas. Defecto de llenado neto de la rama para el segmento anterior del lóbulo superior izquierdo, con extensión a ramas subsegmentarias, compatible con trombo agudo. Tronco de la arteria pulmonar mide 29 mm de diámetro. Aumento del tamaño cardiaco, con dilatación del ventrículo izquierdo. Relación VD/VI < 1. Aorta y vena cava superior de calibre normal. Árbol traqueo-bronquial principal permeable. Pulmones escasamente insuflados, sin imágenes de condensación ni nódulos de aspecto sospechoso. Engrosamiento septal liso y peribroncovascular en ambos lóbulos inferiores. Atelectasias lineales bibasales. Leve derrame pleural derecho, pericardio sin alteraciones. Adenopatías mediastínicas paratraqueales anteriores y subaórticas de hasta 12 mm. Esqueleto torácico sin lesiones de aspecto agresivo.
Impresión diagnóstica: Tromboembolismo pulmonar, sin signos de sobrecarga derecha. No hay evidencias de neumonía actual. Cardiomegalia, dilatación del ventrículo izquierdo, signos de edema pulmonar intersticial. Derrame pleural derecho leve.